Informe de TC de tórax
Antecedentes: Limitación crónica al flujo aéreo. Baja de peso.
Descripción de hallazgos: Tráquea y bronquios permeables. Leve engrosamiento de paredes bronquiales. Enfisema pulmonar de predominio paraseptal con bulas de hasta 33 mm. Tenue opacidades nodulares centrolobulillares en las regiones superiores. No se observan focos de condensación o nódulos mayores de 5 mm. Superficies pleurales normales. Aorta torácica y calibre normal. Arteria subclavia derecha aberrante como variante. Placas de calcio escasas en la pared aórtica y el territorio coronario izquierdo. Corazón de tamaño normal. Linfonodos hiliares y mediastínicos sin alteraciones. Estructura ósea sin lesiones destructivas o infiltrativas. Aumento de partes blandas alargado y concéntrico en relación al cuerpo esternal, asociado a un aumento de densidad del tejido subcutáneo anterior, sin lesiones masiformes a este nivel. No se observan una evidente lesión ósea, solo discreta esclerosis focal irregular en el tercio medio del cuerpo esternal. La cortical posterior están mal delimitada a este nivel Fractura a nivel de la unión condrocostal de la octava y novena costilla izquierda. Linfonodos cervicales inferiores y axilares normales. Cicatriz renal izquierda.
Impresión: Aumento de partes blandas periesternal y leve alteración de estructura ósea a este nivel. Se sugiere considerar evaluación con Resonancia magnética. Fractura de la unión condrocostal en la octava y novena costilla izquierda. Enfisema pulmonar. Aterosclerosis aórtica y coronaria.